TC DE TÓRAX

HALLAZGOS:
Árbol tráqueo-bronquial principal permeable. Grandes vasos mediastínicos de trayecto y calibre normal. Pulmones bien insuflados, con densidades lineales de aspecto residual en el lóbulo medio y lóbulo inferior derecho, sin variación significativa en comparación a examen previo. Pequeño nódulo calcificado en el lóbulo superior izquierdo, de aspecto benigno, sin cambios. No se observa derrame pleural. No se observan linfonodos mediastínicos aumentados de tamaño Corazón de tamaño normal.

IMPRESIÓN DIAGNÓSTICA:
Examen sin signos sugerentes de diseminación intratoracica de su enfermedad de base.